TOMOGRAFÍA COMPUTADA DE TÓRAX
HALLAZGOS: Artefacto por movimiento respiratorio lo que limita la evaluación de la imagen. Cambios post quirúrgicos de resecciones pulmonares parciales bilaterales, con material de sutura. Tráquea y bronquios principales permeables. Ocupación de los bronquios del lóbulo inferior derecho por material de baja densidad, posiblemente secreciones. Moderado a severo derrame pleural derecho, con áreas de alta densidad y burbujas de gas en su espesor, lo que sugiere componente hemático , y organización. Atelectasia casi completa del lóbulo inferior derecho, y parcial del lóbulo medio y de los segmentos superiores, más acentuado en este último. El parénquima insuflados, presenta opacidad reticular periférica de predominio basal, que puede reflejar una enfermedad pulmonar intersticial. En torno a los haces broncovasculares del lado lóbulo superior derecho en media de consolidación nodular de aproximadamente 3 cm, y en la región central del segmento basal anteromedial del lóbulo inferior izquierdo y un nódulo bien delimitado de 25 mm, ambos con aspecto sospechoso de lesiones neoplásicas. Aglomerados adenopáticos paratraqueal inferior derecho, hiliares bilaterales, subcarinales, interlobares izquierdos y lobares en este mimos último lado, de hasta 32 mm. de diámetro. No se observa derrame pleural ni neumotórax a izquierda. Corazón de tamaño normal. No observo derrame pericárdico. Adenopatía cervical baja derecha de hasta 15 mm. Grandes vasos mediastínicos de calibre y trayecto normales. Calcificaciones parietales de arterias coronarias y del origen de algunos vasos supraaórticos. Espondilosis dorsal de múltiples sedimientos contiguos. No se observan lesiones óseas traumáticas ni destructivas. Enfisema y aumento de la densidad del tejido adiposo en la pared torácica, bilateral, de aspecto postquirúrgico.
IMPRESIÓN: Lesiones nodulares centrales en el lóbulo superior derecho y lóbulo inferior izquierdo. Moderado derrame pleural derecho hemático y elementos de organización, asociado a atelectasias pasivas de los lóbulos inferiores principalmente. Múltiples conglomerados adenopáticos hiliares y mediastínicos bilaterales de aspecto neoplásico. Alteración pulmonar intersticial sin elementos de especificidad. Ateromatosis de arterias coronarias. Leve a moderado enfisema de las partes blandas de la pared torácica en forma bilateral. Los hallazgos descritos a nivel de la columna dorsal están en el contexto de una hiperostosis esquélica difusa ideopática.